Informe de TC de tórax
Hallazgos: Estudio artefactuado por movimiento respiratorio. Arbol traqueo-bronquial principal permeable. Bronquio para segmento posterior basal derecho con contenido mucoso. Focos de condensación asociadas a áreas de vidrio esmerilado en segmentos posteriores de ambas bases pulmonares. No se observa nódulos sospechosos. Bandas atelectásicas en ambas bases. Pequeña área de enfisema centrolobulillar pulmonar izquierdo. No se observa derrame pleural ni pericárdico. Vasos supraaórticos de configuración normal. Corazón de tamaño normal, ventrículo derecho aumentado de diámetro mide 44 mm, arteria pulmonar dilatada mide 33 mm de diámetro. Calcificaciones en la válvula aórtica. Adenopatía subcarinal de 12 mm de diámetro menor, y otro de menor tamaño parcialmente calcificado. Adenopatías hiliares bilaterales, el mayor a izquierda de 11 mm, de aspecto reactivo. Columna dorsal con cambios degenerativos. Esqueleto torácico sin lesiones óseas traumáticas ni infiltrativas.
Impresión: Focos de condensación en aspectos posteriores de ambas bases pulmonares compatible con neumonía. Aumento de calibre de la arteria pulmonar.